DESCRIPCIÓN DE HALLAZGOS: Examen técnicamente adecuado, con buen contraste de la arteria pulmonar. No se observan defectos de llene intraluminales sugerentes de trombos. El tronco de la arteria pulmonar mide 20 mm. Cavidades cardíacas de tamaño normal con relación VD/VI <1. El resto de los grandes vasos mediastínicos de trayecto y calibre normales. Ateromatosis calcificada de aorta. El defecto de llene descrito en la vena subclavia derecha en el examen anterior ya no es visible. No se observa derrame pericárdico ni derrame pleural. Arbol traqueobronquial principal permeable. Pulmones adecuadamente insuflados, sin focos de condensación. Pequeña banda atelectásica en el lóbulo medio. El nódulo de 4 mm descrito en el segmento apical en el lóbulo superior derecho no presenta cambios respecto a examen previo. Pequeños nódulos calcificados en el segmento basal lateral del LID, de aspecto benigno, sin cambios. Pequeño nódulo periférico poligonal en el segmento basal anterior del lóbulo inferior derecho, sugerentes de un linfonodo. No se observan linfonodos mediastínicos aumentados de tamaño. Sutura metálica a nivel de esófago distal con esófago-entero-anastomosis.
IMPRESIÓN DIAGNÓSTICA: Examen negativo para tromboembolismo pulmonar. Nódulos pulmonares sin cambios respecto a examen previo. Cambios post quirúrgicos de esófago distal con signos de esófago-entero-anastomosis.